Tomografía computada de tórax
Hallazgos: Extenso neumomediastino. Extenso enfisema de las partes blandas cervicales bilaterales, moderado de la región torácica anterior derecha y leve axilar bilateral. Neumoperitoneo. Tráquea y bronquios principales permeables. Pulmones sin focos de condensación ni nódulos sospechosos. Bandas atelectásicas bibasales, mayores en base pulmonar izquierda. No se identifica derrame pleural ni pericárdico. No se identifica linfonodos mediastínicos aumentados de tamaño. Grandes vasos mediastínicos de calibre y trayecto conservado. Corazón de tamaño normal. Esqueleto torácico sin lesiones infiltrativas ni traumáticas evidentes. Hernia hiatal.
Impresión diagnóstica: Extenso neumomediastino y enfisema de las partes blandas torácicas y cervicales según lo descrito.